TC de tórax

Hallazgos:
Arbol tráqueo bronquial principal permeable. Pulmones adecuadamente insuflados, sin imágenes de condensación. Bandas de aspecto cicatriciales y algunas bronquiectasias por tracción en segmento apical del LSI (en relación a cisura mayor) y segmento superior del LID, sin cambios significativos. Respecto a esta última se observa un nódulo paracisural calcificado de 8 mm de díametro, que no ha presenta cambios. Pequeños nódulos calcificados bilaterales de aproximadamente 2 mm de diámetro. Corazón de tamaño normal. Pericardio sin alteraciones. Grandes vasos mediastínicos de trayecto y calibre normales. El tronco de la arteria pulmonar mide 29 mm. No se observan linfonodos mediastínicos aumentados de tamaño. Calcificaciones parietales de la aorta y ramas coronarias. No se observa derrame pleural. Leve dilatación del esófago torácico. Hernia de Bochdalek derecha con contenido adiposo. Esqueleto torácico sin lesiones destructivas. En imágenes de abdomen superior se observa diverticulosis del colon, sin signos de complicación.

Impresión:
Leve dilatación del esófago. Bandas cicatriciales y bronquiectasias por tracción en ambos pulmones, sin cambios respecto a examen previo. Diverticulosis.